TC de tórax
Hallazgos: Vía aérea principal permeable. Múltiples nódulos y masas pulmonares bilaterales, de menor tamaño con respecto a estudio previo. En particular, la lesión de mayor tamaño hiliar derecha mide actualmente 32 x 21 mm (previo 44 x 50 mm), infiltra la vena pulmonar superior ipsilateral, con extensión y ocupación de aproximadamente 25% de la aurícula izquierda, menor que en examen anterior. Los restantes nódulos pulmonares también muestran disminución de tamaño. A modo de ejemplo el nódulo del segmento medial del lóbulo medio actualmente mide 17 x 11 mm (imagen 136) y antes era cavitado y de 18 x 17mm. El nódulo del segmento anterior del lóbulo superior derecho mide 15 x 8 mm (imagen 108) y antes 19 x 18 mm. No se observa imágenes de condensación. Ha disminuido el derrame pleural derecho, actualmente de leve cuantía. No se observa derrame pleural izquierdo. Corazón de tamaño normal. No se observa derrame pericárdico. No se identifican linfonodos mediastínicos aumentados de tamaño. Restantes grandes vasos mediastínicos de calibre normal. Esqueleto torácico sin lesiones infiltrativas evidentes. Cambios degenerativos multisegmentarios en la columna dorsal, sin cambios. Nódulo en el plano dermo-epidérmico dorsal parasagital derecho de 11 mm, sin variaciones significativas. Reservorio de quimioterapia supraclavicular derecho, con extremo distal del catéter en aurícula derecha.
Impresión: Nódulos y masas pulmonares bilaterales, con masa tumoral intraauricular izquierda que se extiende desde la vena pulmonar superior derecha, de menor tamaño respecto a estudio previo. Disminución del derrame pleural derecho, actualmente de leve cuantía.